Informe de TC de tórax

Hallazgos:
Examen técnicamente adecuado, con buena opacificación de la arteria pulmonar y sus ramas. No se observan defectos de llene en el árbol arterial pulmonar compatibles con trombos. Tronco de la arteria pulmonar de 26 mm de diámetro, sin cambios. Cámaras cardiacas de tamaño aumentado, con relación VD/VI < 1. Calcificación de la válvula mitral y de las arterias coronarias. Pericardio sin alteraciones Grandes vasos mediastínicos sin alteraciones. Ateromatosis aórtica y los troncos supraaórticos Adenopatías paratraqueales, subcarinales y prevasculares, la de mayor tamaño de 13 mm. Derrame pleural bilateral mayor a derecha. Foco de condensación - atelectasia basal derecho, y atelectasias segmentarias en lóbulo medio y língula y lóbulo inferior izquierdo, asociado derrame pleural bilateral mayor derecha. Engrosamiento septal asociado a áreas de vidrio esmerilado peribroncovascular bilateral, de predominio basal. Nódulo sólido de 7 mm en el segmento basal anteromedial del LII. Nódulos en vidrio esmerilado bilaterales, de mayor tamaño de 8 mm en el segmento apicoposterior de lóbulo superior izquierdo Árbol traqueo-bronquial principal permeable. Esqueleto torácico sin lesiones traumáticas ni infiltrativas evidentes.

Impresión:
Examen sin evidencias de tromboembolismo pulmonar. Algunos signos de congestión pulmonar. Condensación - atelectasia basal derecha. Nódulos en vidrio esmerilado bilaterales, posiblemente en contexto inflamatorio - infeccioso. Derrame pleural bilateral mayor a derecha. Adenopatías mediastínicas. Bandas atelectásicas subsegmentarias en lóbulo medio, língula y lóbulo inferior izquierdo, posiblemente pasivas por hipoventilación. Nódulo sólido en el lóbulo inferior izquierdo, de origen indeterminado Cardiomegalia. Calcificaciones en las arterias coronarias y válvula mitral Ateromatosis aórtica.